TC DE TÓRAX

DESCRIPCIÓN DE HALLAZGOS:
Árbol traqueobronquial principal permeable. Parénquima pulmonar sin imágenes de condensación ni nódulos sospechosos. Enfisema pulmonar de predominio centrolobulillar mayor en la regiones medias y superiores. Pequeños nódulos sólidos con aspecto de linfonodos intrapulmonares (Imagen 101 y 236). Nódulo sólido subpleural con aspecto de impactación mucosa. (Imagen 90). Algunos pneumoceles, el mayor de 24 mm en el LSI. Bandas atelectásicas bibasales, LM y língula. Superficies pleurales sin alteraciones. Corazón de tamaño normal. Leve cantidad líquido pericardio Grandes vasos mediastínicos de trayecto y calibre normales. Índice de calcio coronario = 0. No se observa linfonodos mediastínicos aumentados de tamaño. No se aprecia lesiones óseas traumáticas ni destructivas.

IMPRESIÓN:
Enfisema pulmonar.